Hallazgos:
Vía aérea central permeable. No se observa linfonodos mediastínicos aumentados de tamaño. No se observan nódulos pulmonares sospechosos. Grandes vasos mediastínicos de trayecto y calibre normales. Corazón de tamaño normal. Pericardio fino. Tejido tímico en mediastino anterior.

Impresión:
Sin hallazgos significativos.